Hallazgos:
Escasas secreciones a nivel de la traquea. Atelectasia completa del lóbulo medio e inferior derecho con ascendo del hemidiafragma asociado a ocupación del lumen del bronquio intermediario por contenido hipodenso e imagenes densas que podrian corresponder a calcificaciones, otra posibilidad es sutura. Atelectasias subsegmentarias basales a izquierda. No se observan focos de condensación ni nódulos de aspecto sospechoso. No se observa derrame pleural. Pericardio sin alteraciones. Corazón aumentado de tamaño. Ateromatosis de arterias coronarias. El tronco de la arteria pulmonar mide 31 mm. Aorta torácica de calibre conservado. Como variante anatómica destaca origen aberrante de la arteria subclavia derecha con un trayecto retroesofágico. Ateromatosis calcica de aorta y troncos supra-aorticos. Linfonodos mediastinicos prominentes a nivel paratraqueal inferior bilaterales, de hasta 7 mm. Esófago distendido, con contenido hidroaereo. Acuñamiento anterior del cuerpo vertebral del T12. Resto de esqueleto torácico sin lesiones traumáticas ni infiltrativas evidentes.

Impresión:
Ascenso del hemidiafragma derecho con atelectasia completa del lóbulo medio e inferior derecho, de aspecto secuelar.Correlacionar con antecedentes clínicos. Cardiomegalia. Ateromatosis aorto-coronaria. Aumento del calibre del tronco de la arteria pulmonar que puede estar en contexto de hipertensión pulmonar.